Tomografía computada de tórax
Hallazgos: Examen técnicamente adecuado, con buena opacificación de la arteria pulmonar y sus ramas. No se observan defectos de llene en el árbol arterial pulmonar compatibles con trombos. Tronco de la arteria pulmonar de 23 mm de diámetro. Cámaras cardiacas de tamaño conservado, con relación VD/VI < 1. Cambios postquirúrgicos de cirugía de revascularización miocárdica. Grandes vasos mediastínicos sin alteraciones. Ateromatosis aórtica, coronaria y de vasos supraaórticos. No se observan linfonodos mediastínicos aumentados de tamaño. Superficies pleurales y pericardio sin alteraciones. Árbol traqueo-bronquial principal permeable. Pulmones adecuadamente insuflados, sin imágenes de condensación ni nódulos. Esqueleto torácico sin lesiones traumáticas ni infiltrativas. Cambios degenerativos multisegmentarios de la columna dorsolumbar. Alambres de esternotomía línea media continuos.
Impresión: Examen sin evidencias de tromboembolismo pulmonar ni signos de sobrecarga ventricular. Cambios postquirúrgicos intratorácicos según lo descrito.